TC de tórax
Hallazgos: Tráquea y bronquios fuentes permeables. Derrame pleural derecho leve a moderado y extenso derrame pleural izquierdo, con densidad de liquido y pequeños lóculos en el lóbulo superior y en la cisura mayor. Atelectasia casi completa del lóbulo inferior izquierdo, parcial de la língula y del lóbulo inferior derecho. Leve engrosamiento septal liso bilateral. Grandes vasos mediastínicos de calibre conservado. Calcificaciones aórticas. Corazón de tamaño normal, no se observa derrame pericárdico. Calcificaciones en arterias coronarias. No se identificaron adenopatías. Acuñamiento del cuerpo vertebral T7, con leve pérdida de alineamiento del muro posterior.
Impresión: Extenso derrame pleural izquierdo loculado. Leve a moderado derrame pleural derecho. Atelectasias bilaterales. Ateromatosis aortocoronaria. Algunos signos de edema pulmonar. Acuñamiento vertebral dorsal.